DESCRIPCIÓN DE HALLAZGOS:
Árbol traqueobronquial principal permeable. Parénquima pulmonar sin imágenes de condensación ni nódulos sospechosos. Líquido laminar pleural derecho y cambios de aspecto postquirúrgico pleuropulmonares derechos, con atelectasia del lóbulo medio. Corazón de tamaño normal. Pericardio sin alteraciones. Grandes vasos mediastínicos de trayecto y calibre normales. No se observa linfonodos mediastínicos aumentados de tamaño. Pequeña hernia de Bochdalek bilateral con contenido adiposo. No se identifica hernia hiatal. Adenopatía cervical baja derecha de 12 mm en eje mayor. No se aprecia lesiones óseas destructivas. Fracturas antiguas del 4º y 5º arcos costales derechos. Atrofia de la musculatura dorsal lateral derecha.

IMPRESIÓN:
Pequeña adenopatía cervical baja, inespecífica. Cambios de aspecto postquirúrgico pleuropulmonares derechos.